Tomografía computada de tórax

Descripción de hallazgos:
Vía aérea principal permeable. No se observa focos de condensación. Múltiples nódulos pulmonares sólidos bilaterales de distribución aleatoria, de distintos tamaños, los mayores en el lóbulo inferior derecho, alcanzan 12 mm, han aumentado significativamente en número y tamaño. Patrón de atenuación en mosaico pulmonar bilateral, con menor número estructuras vasculares en las áreas hipodensas y que corresponden a atrapamiento aéreo en adquisición en espiración. No se observa derrame pleural. Grandes vasos mediastínicos permeables y de calibre conservado. Corazón de tamaño normal, no se observa derrame pericárdico. Linfonodos paratraqueal inferior derecho de 12 mm, paracardíaco derecho de 5 mm y en cadena mamaria interna derecha de hasta 15 mm en el eje menor. Adenopatías axilares derechas, la mayor de 36 mm, todos estos de mayor tamaño Masa sólida mal delimitada de contornos lobulados en la mama derecha, que alcanza el plano cutáneo, mide aproximadamente 8 cm en su eje mayor en el plano axial, significativamente mayor, se acompaña de engrosamiento del plano dermo-epidérmico de la región pectoral derecha. Aumento de tamaño difuso de la glándula tiroides. No se observa lesiones óseas de tipo infiltrativo.

Impresión diagnóstica:
Masa mamaria derecha neoplásica asociada a adenopatías axilares, mediastínicas y en cadena mamaria interna ipsilaterales y nódulos pulmonares bilaterales, compatibles con implantes secundarios, todos de mayor tamaño en examen previo. Ateromatosis aortocoronaria. Signos de bronquiolitis constrictiva. Bocio difuso.